Hallazgos: Árbol traqueo-bronquial principal permeable. Pulmones adecuadamente insuflados. Se observa múltiples nódulos centrolobulillares confluentes, que determinan focos de condensación asociado a broncograma aéreo en el segmento lingular del LSI y ambos lóbulos inferiores, mayor a izquierda. Banda atelectásica basal derecha. Superficies pleurales y pericardio sin alteraciones. Corazón de tamaño normal. Grandes vasos mediastínicos de trayecto y calibre normales. Adenopatía subcarinal de 11 mm. Esqueleto torácico sin lesiones.
Impresión: Múltiples focos de condensación en el LSI y en ambos lóbulos inferiores.